TC de tórax

Descripción de hallazgos:
Árbol traqueo-bronquial principal permeable. Escasa cantidad de secreciones traqueales. Pulmones adecuadamente insuflados, sin imágenes de condensación ni nódulos sospechosos. Superficies pleurales y pericardio sin alteraciones. Corazón de tamaño normal. Calcificaciones coronarias. Aorta y arteria pulmonar de calibre normal. Placas parietales aorticas y de vasos supra-aorticos parcialmente calcificadas. No se observa adenopatías mediastinicas. Esqueleto torácico sin lesiones traumáticas ni infiltrativas evidentes. En la región paravertebral lumbar derecha se observa lesión ya conocida. Quiste renal izquierdo.

Impresión diagnóstica:
Ateromatosis aorto-coronaria y de vasos supra-aorticos. Quiste renal izquierdo.